Tomografía computada de tórax

Hallazgos:
Árbol traqueobronquial principal permeable. Grandes vasos mediastínicos de trayecto y calibre normales. En la región del mediastino anterosuperior donde previamente estaba localizada la masa actualmente se observa el remanente tímico prominente y algunos linfonodos aumentados de tamaño hasta 10 mm de diámetro menor. Pulmones adecuadamente insuflados, sin focos de condensación ni nódulos. No se observa derrame pleural ni neumotórax. Corazón de tamaño normal. Catéter venoso subclavio izquierdo con extremo en vena cava superior. Linfonodo cervical inferior derecho aumentado de tamaño (15 mm). Adenopatía supraclavicular derecha que estaba presente en estudio anterior.

Impresión:
Control Linfoma de Hodgkin con linfonodos mediastínicos, supraclavicular y cervical inferior derecho aumentados de tamaño que pueden corresponder a enfermedad residual o recidiva.